TOMOGRAFÍA COMPUTADA DE TÓRAX
HALLAZGOS: Prótesis de aorta ascendente, sin dilataciones aneurismáticas en su vecindad. El origen de la arteria coronaria se ve permeable. Troncos supraaórticos permeables sin evidencias de disección ni hematoma mural. Aorta descendente de calibre normal. No observo colecciones ni evidencias de proceso inflamatorio mediastínico, esternotomía consolidada. Derrame pericárdico de leve cuantía. Arteria pulmonar de calibre normal. Tráquea y bronquios principales permeables, enfisema pulmonar de carácter leve. Múltiples nódulos pulmonares agrupados en segmento ápico-posterior del lóbulo superior izquierdo, que han disminuido respecto al control previo.
IMPRESIÓN DIAGNÓSTICA: Control de pseudo aneurisma de la aorta ascendente operado sin evidencias de complicación vascular. Patrón micronodular localizado en lóbulo superior izquierdo, que ha disminuido con respecto a control previo y plantea como primera posibilidad una bronquiolitis. Enfisema pulmonar leve.